TC de tórax

Descripción de hallazgos:
Árbol traqueo-bronquial principal permeable. Pulmones sin imágenes de condensación. Los nódulos sólidos de 3 y 4 mm en el segmento superior del LID no presentan cambios (imagen 158). No han aparecido nuevos nódulos. Atelectasias subsegmentarias de LII y del LM, sin variaciones. Leve enfisema paraseptal bilateral en lóbulos superiores, sin cambios. Superficies pleurales y pericárdica sin alteraciones. Corazón de tamaño normal. Grandes vasos mediastínicos de trayecto y calibre normales. En este estudio no dirigido, ya no se identifica defectos de llene en las ramas principales de las arterias pulmonares, específicamente de las ramas para el lóbulo medio, vistos en examen previo. Ateromatosis aortica y en el origen de la subclavia izquierda. Leve dilatación de arterias bronquiales derechas, desde aorta descendente proximal, hasta 2,3 mm. No se observa linfonodos mediastínicos aumentados de tamaño. Esqueleto torácico sin lesiones traumáticas ni infiltrativas evidentes. Pequeña hernia hiatal por deslizamiento. Glándula tiroides muy pequeña.

Impresión diagnóstica:
Pequeños nódulos pulmonares derechos, indeterminados y sin cambios. Enfisema pulmonar leve. Ateromatosis aórtica. Pequeña hernia hiatal.